Informe de TC de tórax
Hallazgos: Árbol traqueo-bronquial principal permeable. Múltiples nódulos pulmonares con densidad de partes blandas y distribución aleatoria, algunos presentan mayor tamaño que estudio anterior: nódulo del segmento medial del lóbulo medio (imagen 177) aumentó de 8 a 11 mm; nódulo subpleural basal posterior del lóbulo inferior derecho aumentó de 8 a 12 mm (imagen 242); nódulo en segmento apical del lóbulo superior derecho (imagen 97) aumentó de 3 a 7 mm; nódulo adyacente las estructuras vasculares del segmento basal posterior del lóbulo inferior derecho mide 8 mm, sin cambios (imagen 202) y nódulo de la língula de 5 mm sin cambios (imagen 204). También han aparecido pequeños nódulos menores de 5 mm. No observo imágenes de condensación. Superficies pleurales sin alteraciones. Masa de partes blandas de bordes bien delimitados del espacio prevascular del mediastino anterior, que contacta la pared anterior del pericardio, con plano de clivaje adiposo con respecto al tronco de la arteria pulmonar y la pared anterior del tórax. Esta masa mide aproximadamente 28 x 36 mm, sin cambios respecto a estudio previo. Corazón de tamaño normal. Grandes vasos mediastínicos de trayecto y calibre normales. Esqueleto torácico sin lesiones traumáticas ni infiltrativas evidentes. Reservorio de quimioterapia en región pectoral derecha con catéter con extremo distal en vena cava superior.
Impresión diagnóstica: Masa mediastínica anterior estable en tamaño. Nódulos pulmonares bilaterales con aumento de tamaño con respecto a estudio previo.